INFORME DE TC DE TÓRAX

HALLAZGOS:
Artefacto de movimiento. Adecuado contraste de arteria pulmonar y ramas segmentarias. No se observan defectos de llene sugerentes de trombos. Arteria pulmonar de calibre normal. Cámaras cardiacas de tamaño normal, sin desviación de septo y con relación VD/VI menor a 1. Leve engrosamiento pericárdico, sin derrame significativo. Árbol tráqueo-bronquial principal permeable. No se observa imágenes de condensación. No se observa derrame pleural ni neumotórax. No se observa linfonodos mediastínicos aumentados de tamaño.

IMPRESIÓN DIAGNÓSTICA:
Examen sin evidencias de tromboembolismo pulmonar. Leve engrosamiento pericárdico.